Tomografía computada de tórax

Descripción de hallazgos:
Examen técnicamente adecuado, con buena opacificación de la arteria pulmonar y sus ramas. No se observan defectos de llene en el árbol arterial pulmonar compatibles con trombos. Tronco de arteria pulmonar de 34 mm de diámetro. Corazón aumentado de tamaño, con relación VD/VI menor a 1. En el mediastino anterior, inmediatamente anterior al pericardio se observa lesión de aspecto quístico ovalada que mide 79 x 32 x 36 mm en los ejes transverso, anteroposterior y longitudinal respectivamente, de origen indeterminado. Elongación y tortuosidad de los principales vasos mediastínicos. Ateromatosis mixta del cayado aórtico y aorta descendente. No identifico adenopatías. Árbol traqueo-bronquial principal permeable. Leve enfisema centrolobulillar bilateral. No identifican condensaciones ni nódulos sospechosos de malignidad. Superficies pleurales y pericardio sin alteraciones. Aumento de la cifosis dorsal. Osteofitos marginales multisegmentarios en la columna torácica con anquilosis de los cuerpos vertebrales

Impresión:
Examen negativo para tromboembolismo pulmonar. Leve dilatación de arteria pulmonar, inespecífico. Lesión quística mediastina anterior, de origen indeterminado. Leve enfisema centrolobulillar. Ateromatosis del arco aórtico y aorta ascendente. Aumento de la cifosis dorsal asociado a anquilosis de los cuerpos vertebrales torácicos, que podrían estar en contexto de espondiloartropatía.